Tomografía computada de tórax

Descripción de hallazgos:
Árbol traqueo-bronquial principal permeable. Foco de condensación ubicado en el segmento apico-posterior del LSI, asociado a opacidades parcheadas en vidrio esmerilado. Se identifican otros focos de relleno alveolar a nivel del segmento superior y segmentos basales del LII asociadas a algunas opacidades centrolobulillares. No se identifican nódulos de aspecto sospechoso. Superficies pleurales y pericardio sin alteraciones. Corazón de tamaño normal. Grandes vasos mediastínicos de trayecto y calibre normales. Linfonodos mediastínicos en relación a los grupos paratraqueal inferior izquierdo y para-aortico, de hasta 10 mm. Esqueleto torácico sin lesiones traumáticas ni infiltrativas evidentes. Esteatosis hepática.

Impresión:
Focos de condensación y relleno alveolar, de probable origen inflamatorio-infeccioso.